Tomografía computada de tórax

Descripción de hallazgos:
Árbol tráqueo-bronquial principal permeable. Grandes vasos mediastínicos de trayecto y calibre normal. Compromiso pulmonar difuso caracterizado por aumento difuso de atenuación del parénquima en vidrio esmerilad, con respeto relativo de la periferia. Escasas áreas de retículo intralobulillar. No se observa panalización. Nódulo completamente calcificado paracisural derecho, de 4 mm. No se observa derrame pleural. No se observa linfonodos mediastínicos aumentados de tamaño. Corazón de tamaño normal. Placas ateromatosas en aorta torácica.

Impresión:
Compromiso pulmonar difuso con vidrio esmerilado como patrón predominante. Considerando el antecedente de hemoptisis, se plantea como primera posibilidad una hemorragia alveolar.